Informe de TC de tórax

Hallazgos:
Examen técnicamente adecuado, con buena opacificación de la arteria pulmonar y sus ramas. Defectos de llene compatibles con trombos a nivel de la arteria para el lóbulo superior y del lóbulo inferior derechos con extensión a ramas segmentarias medial y posterior. También se observa defecto de llene a nivel e la arteria para el segmento anteromedial del lóbulo inferior izquierdo Tronco de la arteria pulmonar de26 mm de diámetro. Relación VD/VI < 1. No se observan linfonodos mediastínicos aumentados de tamaño. Corazón de tamaño normal. Derrame pleural asociado a focos de condensación atelectásica bibasales. Árbol traqueo-bronquial principal permeable. Nódulo en vidrio esmerilado de 4 mm en la periferia del segmento anterior del lóbulo superior derecho Esqueleto torácico sin lesiones.

Impresión diagnóstica:
Hallazgos compatibles con tromboembolismo pulmonar bilateral sin signos de hipertensión pulmonar. Derrame pleural y condensaciones atelectásicas secundarias bibasales. Nódulo pulmonar de naturaleza indeterminada.